TC de tórax

Hallazgos:
Tráquea y bronquios principales permeables. Pulmones poco insuflados, fenómenos atelectásicos basales izquierdos. Opacidad mal delimitada, nodular en el lóbulo inferior derecho, de 6 mm, y otras de menor tamaño, sin cambios con respecto a estudio previo del día 5 de Enero. Corazón y vasos del mediastino de calibre y trayecto normal. Acentuada ateromatosis de la aorta torácica. Corazón aumentado de tamaño con crecimiento de ambas aurículas. No observo derrame pericárdico. Hay leve derrame pleural bilateral. Las imágenes de abdomen superior muestran leve ascitis, signos de daño hepático crónico, y una aparente colección a nivel del flanco izquierdo que se sugiere estudiar dirigidamente.

Impresión:
Imagen de leve ascitis, y una aparente colección líquida en el flanco izquierdo, que se sugiere estudiar con tomografía computada de abdomen y pelvis. Pequeñas opacidades nodulares pulmonares estables. Cardiomegalia. Ateromatosis aorto-coronaria.